TC de tórax
Hallazgos: Árbol traqueobronquial principal permeable. No se identifica signos de condensación ni nódulos pulmonares. No se observa derrame pleural. Superficie pleural y pericardio sin alteraciones. Corazón aumentado de tamaño, por dilatación del VD, con abombamiento del septo interventricular basal hacia la izquierda. Arteria pulmonar y aorta son de calibre normal. Drenaje venoso pulmonar anómalo del lóbulo superior derecho al aspecto lateral de la vena cava superior, mediante un vaso de aproximadamente 10 mm de diámetro, que cursa justo por delante de la arteria pulmonar derecha. Las venas que drenan el lóbulo medio también llegan a la vena cava superior, casi a nivel de su desembocadura en la aurícula derecha, en un vaso de aproximadamente 7 mm. No se observan adenopatías mediastínicas. No se observa lesiones óseas traumáticas ni infiltrativas en esqueleto torácico. Glándula tiroides aumentada de tamaño, de parénquima heterogéneo, con pequeñas imágenes nodulares hipodensas. Leve aumento de densidad del tejido adiposo subcutáneo paravertebral dorsal inferior, posiblemente post quirúrgico.
Impresión diagnóstica: Estudio sin evidencia de diseminación torácica. Drenaje venoso pulmonar anómalo parcial derecho. Dilatación ventricular derecha. Bocio difuso.